Tomografía computada de tórax

Descripción de hallazgos:
Arbol tráqueo bronquial principal permeable, sin cambios respecto a examen previo. Grandes vasos mediastínicos de calibre y trayecto habitual. Pulmones normalmente insuflados. Demuestra similares hallazgos que en examen anterior caracterizados por un foco de condensación en lóbulo inferior izquierdo que ha disminuido levemente de tamaño en este control, persistiendo de contornos mal definidos y con broncograma aéreo. Persisten las opacidades de relleno alveolar en la periferia de ambos lóbulos inferiores que impresionan de similar número que en examen previo. Existen nódulos de distintos tamaños de distribución subpleural y peribronco-vascular que se mantienen en tamaño y número con respecto a examen previo. No se observa derrame pleural ni neumotórax. Corazón de tamaño normal. Adenopatía subcarinal de similar tamaño que en examen previo. No se observan otras variaciones.

Impresión:
Enfermeda pulmonar multifocal. Patrón nodular difuso que se ha mantenido estable con respecto a examen previo. Leve disminución de tamaño de la condensación descrita en el lóbulo inferior izquierdo.